Informe de TC de tórax

Hallazgos:
Examen técnicamente adecuado, con buena opacificación tronco de la arteria pulmonar y las ramas principales. Las ramas arteriales pulmonares subsegmentarias de los segmentos basales reciben escasa cantidad de medio de contraste. En estas condiciones, no se observan defectos de llene compatibles con trombos. Tronco de la arteria pulmonar de 26 mm de diámetro. Cámaras cardiacas de tamaño conservado, con relación VD/VI < 1. Grandes vasos mediastínicos sin alteraciones. Catéter venoso central subclavio derecho con su extremo en vena cava superior. Adenopatías paratraqueales, subcarinales, paraaórticas, periesofágicas e hiliares de hasta 20 mm. Superficies pleurales y pericardio sin alteraciones. Árbol traqueo-bronquial principal permeable. Dos pequeños traqueoceles, el mayor de 14 mm. Atelectasia del LSD, de aspecto cicatricial, con múltiples formaciones quísticas. Áreas de panalización en la periferia de ambas bases pulmonares. Foco de condensación con áreas de densidad en vidrio esmerilado periféricas en el LII. Esqueleto torácico sin alteraciones significativas.

Impresión diagnóstica:
Examen sin evidencias de tromboembolismo pulmonar. Foco de condensación en el LII. Algunos signos de fibrosis pulmonar, con áreas de panalización en la periferia de ambas bases pulmonares. Atelectasia del LSD, de aspecto cicatricial, con múltiples formaciones quísticas. Adenopatías mediastínicas e hiliares, inespecíficas.